Tomografía computada de tórax

Hallazgos:
Examen con adecuada opacificación del tronco de la arteria pulmonar y sus ramas, sin identificar defectos de llene compatibles con trombos. El tronco de la arteria pulmonar mide 32 mm. Restantes grandes vasos mediastínicos de calibre normal, permeables. Placas calcificadas aórticas. Corazón aumentado de tamaño, con dilatación de cavidades izquierdas. Relación VD/VI menor a 1. Calcificaciones coronarias. Pericardio fino, sin derrame. Pulmones hipoinsuflados. Tráquea permeable. Secreciones traqueales y en los bronquios fuente derecho y lobar inferior izquierdo, que por algunos segmentos ocupan completamente el lumen. Se asocia a atelectasia casi completa de lóbulo inferior izquierdo. Existen otras atelectasias en banda bilaterales. Leve enfisema paraseptal. Opacidades en vidrio esmerilado parcheadas bilaterales, de predominio central asociadas a discreto engrosamiento liso septal de aspecto congestivo. No se observan nódulos sospechosos. Moderado derrame pleural izquierdo, sin signos de loculación. No se observa derrame pleural a derecha. No se aprecian linfonodos mayores de 10 mm. No se identifican lesiones óseas de aspecto agresivo. Tiroides con calcificación en el lóbulo izquierdo.

Impresión:
Examen sin evidencia de tromboembolismo pulmonar. Signos de congestión pulmonar. Cardiomegalia leve con dilatación de cavidades izquierdas. Moderado derrame pleural izquierdo y atelectasia lobar inferior izquierda. Leve dilatación de la arteria pulmonar. Leve enfisema pulmonar Ateromatosis aortocoronaria.